Hallazgos: Árbol traqueo-bronquial principal permeable. Pulmones sin imágenes de condensación. No hay cambios de morfología ni tamaño en los nódulos sólidos del segmento superior del lóbulo inferior derecho (imagen 152) ni del ubicado en el segmento lateral del lóbulo medio (imagen 127), actualmente miden 4 y 2 mm respectivamente. Tampoco hay variaciones en los dos nódulos menores de 3 mm del segmento apicoposterior del lóbulo superior izquierdo (imagen 135). No han aparecido nuevos nódulos. Atelectasias subsegmentarias de LII y del LM, sin variaciones. Persiste el leve enfisema paraseptal bilateral en lóbulos superiores, sin cambios. Superficies pleurales y pericárdica sin alteraciones. Corazón de tamaño normal. Grandes vasos mediastínicos de trayecto y calibre normales. Ateromatosis aortica y en el origen de la subclavia izquierda. Persiste leve dilatación de arterias bronquiales derechas. No se observa linfonodos mediastínicos aumentados de tamaño, algunos de ellos calcificados. Esqueleto torácico sin nuevas lesiones traumáticas antiguas, se observan signos de fracturas anteriores costales antiguas a derecha. Cambios degenerativos en la columna dorsolumbar. Resto sin otros hallazgos de relevancia que consignar.
Impresión: Pequeños nódulos pulmonares bilaterales, indeterminados y sin cambios. Enfisema pulmonar leve. Resto sin cambios significativos.